Tomografía computada de tórax

Hallazgos:
Tráquea y bronquios principales permeables. En ambos pulmones se observan signos de enfermedad intersticial difusa caracterizada por la presencia de opacidades lineales irregulares periféricas, bronquiectasias por tracción y panalización, hallazgos más destacados en las regiones inferiores de ambos pulmones. No se observan focos de condensación. Opacidad nodular de 5 mm. adyacente a la cisura menor y nódulo de 8 mm en el segmento posterior del lóbulo inferior derecho. Superficies pleurales normales. Grandes vasos de configuración y calibre conservado. Ateromatosis aórtica y de arterias coronarias. Corazón de tamaño normal. No se observan linfonodos hiliares o mediastínicos aumentados de tamaño. Barra de estabilización de columna cervical.

Impresión diagnóstica:
Fibrosis pulmonar secundaria a colagenopatía. Nódulos pulmonares derechos de aspecto tomográfico indeterminado. Ateromatosis aórtica y de arterias coronarias.